TC DE TÓRAX
DESCRIPCIÓN DE HALLAZGOS: Arbol traqueobronquial principal permeable. El lóbulo medio se ve marcadamente disminuido de volumen, con bronquiectasias. Patrón de compromiso pulmonar difuso caracterizado por finas opacidades reticulares intralobulillares y bronquiolectasias por tracción periféricas, de distribución periférica preferentemente en los lóbulos inferiores, no observo áreas de panalización, ni aumento de la densidad en vidrio esmerilado. No observo derrame pleural. masa redondeade bien delimitada de 3,5 cm. en el mediastino anterior En el mediastino no hay adenopatías, algunos linfonodos calcificados en ubicación subcarinal. Ateromatosis calcificada aórtica. Corazón de tamaño normal. No observo derrame pleural ni pericárdico.
IMPRESIÓN: Masa del mediastino anterior compatible con timoma. Enfermedad pulmonar difusa, con elementos de fibrosis, sin patrón característico de UIP. Atelectasia cicatrizal a nivel del lóbulo medio.